Tomografía computada de tórax

Hallazgos:
Tráquea y bronquios permeables. Han aumentado de tamaño todos los nódulos pulmonares visibles en estudio anterior, por ejemplo un nódulo del lóbulo medio que medía 2.3 cm. actualmente mide 3.4 cm., un nódulo del lóbulo inferior izquierdo que medía 10 mm. ahora mide 17 o un nódulo del lóbulo superior izquierdo que medía 1.6 cm. actualmente mide 2.1 cm. Han aumentado de tamaño también las adenopatías hiliares y mediastínicas. A modo de ejemplo, una adenopatía para-traqueal derecha que medía 13 mm. actualmente mide 27 mm. y una adenopatía subcarinal de 27 mm. mide 44 mm. Corazón y grandes vasos sin cambios. Ha aumentado de tamaño una lesión lítica que se observa en el cuerpo esternal y se ha hecho evidente una lesión ósea en el manubrio esternal, otra en la escápula derecha y una en la escápula izquierda. No se observa derrame pleural.

Impresión:
Aumento de tamaño de los nódulos pulmonares. Aumento de tamaño de las adenopatías hiliares y mediastínicas. Lesiones óseas metastásicas.